HALLAZGOS:
Artefacto de movimiento respiratorio. Tráquea y bronquios principales permeables. Pequeño traqueocele posterolateral derecho y discreta dilatación bronquiolar en lóbulo medio y lóbulo inferior izquierdo. Pulmones bien insuflados, sin imágenes de condensación. Nódulo de 4 mm en segmento apical del lóbulo superior derecho (imagen 63), sin cambios. No han aparecido nuevos nódulos. Atelectasias lineales subsegmentarias basales. Tenues opacidades reticulares adyacentes a osteofitos dorsales inferiores. Superficies pleurales y pericardio sin alteraciones. Corazón aumentado de tamaño. Calcificación de válvula aórtica, aorta, arteria coronaria izquierda y descendente anterior izquierda. Grandes vasos mediastínicos de trayecto normal. Rama derecha de la arteria pulmonar mide 30 mm en este estudio no contrastado, hallazgo inespecífico, sin cambios. No se observa linfonodos mediastínicos mayores de 10 mm. Fractura con signos consolidación en tercio distal de clavícula derecha y en segunda a séptima costillas derechas. Cambios degenerativos dorsales. No se identifica lesiones de aspecto agresivo. Dilatación de vía biliar sin un factor obstructivo evidente.

IMPRESIÓN:
Pequeño nódulo pulmonar en lóbulo superior derecho, sin cambios. Ateromatosis aórtica y coronaria. Fracturas de aspecto antiguo en clavícula y costillas derechas.